Tomografía computada de tórax
Hallazgos: Vía aérea principal permeable, con algunas secreciones traqueales. Nódulo pulmonar izquierdo sólido de 5 mm del segmento apicoposterior. Además se observan pequeños nódulos pulmonares bilaterales calcificados menores de 4 mm. Bandas parenquimatosas subpleurales bilaterales, algunas arciformes y otras paralelas a la superficie pleural. No se observan focos de condensación pulmonares. Mínima cantidad líquido pleural derecho. Corazón aumentado de tamaño a expensas de cavidades izquierdas. Calcificaciones de las arterias coronarias. No se observa derrame pericárdico. Grandes vasos mediastínicos de trayecto y calibre normal. Placas de ateroma calcificadas del arco aórtico y la aorta descendente. Esófago cervical y porción proximal del esófago torácico presentan engrosamiento circunferencial de su pared y aumento de la densidad del tejido adiposo mediastínico adyacente. No se observan colecciones ni gas en el mediastino. No se observan cuerpos extraños con este método. Tiroides levemente aumentada de tamaño. No se observan linfonodos aumentados de tamaño. Esqueleto tóracico sin lesiones traumáticas ni destructivas. Cambios degenerativos de la columna dorsal. Pequeño nódulo de mama derecha de 10 mm. Al menos dos lesiones hipodensas hepáticas. Quistes renales izquierdos, de aspecto simple.
Impresión diagnóstica: Signos inflamatorios de la pared esofágica superior y cambios inflamatorios adyacentes. Nódulo pulmonar izquierdo inespecífico. Ateromatosis aortocoronaria. Cardiomegalia. Nódulo en mama derecha. Bocio leve.